TC de tórax

Hallazgos:
Árbol traqueo-bronquial principal permeable. Pulmones adecuadamente insuflados, sin imágenes de condensación ni nódulos. Superficies pleurales y pericardio sin alteraciones. Corazón de tamaño normal. Grandes vasos mediastínicos de trayecto y calibre normales. No se observan linfonodos mediastínicos aumentados de tamaño. Fractura conminuta de la escápula izquierda. Esqueleto torácico sin lesiones traumáticas ni infiltrativas evidentes. Espondilosis dorsal y cambios degenerativos multisegmentarios. Nódulos tiroideos bilaterales de mayor tamaño de 13 mm a derecha Quistes renales derecho y nódulos hipodensos renales bilaterales, el de mayor tamaño de 3 cm en el tercio superior del riñón derecho. Nódulos hiperdensos en el riñón izquierdo, sugerentes de quistes hemorrágicos.

Impresión:
Fractura conminuta de la escápula izquierda. Nódulos tiroideos bilaterales. Quistes renales derechos. Nódulos hipodensos renales bilaterales y nódulos espontáneamente hiperdensos izquierdos, que podrían corresponder a quistes hemorrágicos